Informe de TC de tórax

Descripción de hallazgos:
Vía aérea principal permeable. No se observa focos de condensación. Los nódulos pulmonares descritos en el estudio previo persisten sin cambios. No se observa nuevos nódulos. No hay signos de derrame pleural. Pericardio sin alteraciones. Moderado enfisema pulmonar centrolobulillar, distribuido preferentemente hacia apical. Grandes vasos mediastínicos de trayecto normal. Aumento del diámetro de la arteria pulmonar, mide hasta 36 mm. Dilatación sacular del arco aórtico. Corazón de tamaño conservado. Extensas placas de ateroma calcificadas en aorta torácica y abdominal, troncos supraórticos, arterias coronarias y en planos valvulares mitral y aórtico. No se observa linfonodos mediastínicos aumentados de tamaño. Pequeña hernia diafragmática posterior derecha, con contenido adiposo. Cambios degenerativos de la columna dorsal. Esqueleto torácico sin lesiones destructivas.

Impresión:
Control de nódulos pulmonares bilaterales, sin cambios. Moderado enfisema pulmonar. Aumento de calibre del tronco arterial pulmonar. Ateromatosis aórtica, coronaria y de troncos supra-aórticos.